Informe de TC de tórax
Descripción de hallazgos: Valvula aórtica tricúspide. con calcificacion en la comisura posterior. Raiz aórtica: Anillo 29 mm Senos: 39 mm. Unión sino tubular: 32 mm 0 de 11. Aorta ascendente 39 mm. Arco aórtico: 30 mm. Istmo 26 mm. Aorta descendente: 28 mm. Tráquea y bronquios principales permeables. Tráqueocele posterolateral derecho. Bronquiectasias quísticas y varicosas en LID, LM, língula y algunas aisladas en LII. Dilatación de arterias bronquiales. No se observa foco de condensación pulmonar. No se observa derrame pleural. Cámaras cardíacas de tamaño normal. No se observa linfonodos mediastínicos aumentados de tamaño.
Impresión diagnóstica: Leve dilatación de la raíz aórtica y aorta ascendente. Calcificación en el plano valvular aórtico. Ateromatosis cálcica aórtica leve. Bronquiectasias bilaterales. .